TC de tórax
Descripción de hallazgos: Se obtiene contraste adecuado de la arteria pulmonar. El tronco de la arteria pulmonar se observa de calibre normal. No se observa defectos de llene sugerentes de trombos. Relación VD/VI menor a 1. Árbol tráqueo-bronquial principal permeable. Grandes vasos mediastínicos de trayecto y calibre normal. Compromiso pulmonar difuso caracterizado por opacidades en vidrio esmerilado, algunas areas de fibrosis cortical (reticulo intralobulillar asociado a bronquioloectasias), densidades centrolobulillares y algunos septos engrosados. No se observa derrame pleural. No se observa linfonodos mediastínicos aumentados de tamaño. Corazón de tamaño normal.
Impresión: Examen sin evidencias de tromboembolismo pulmonar. Enfermedad pulmonar difusa. El conjunto de alteraciones puede guardar relación con neumonitis por hipersensibilidad.